TC de tórax

Descripción de hallazgos:
Vía aérea central permeable, con escasas secreciones traqueales. Tubo endotraqueal bien situado con extremo distal a 26 mm a la carina. Atelectasias subsegmentarias bibasales. No se observan focos de condensación ni nódulos pulmonares sospechosos. Superficies pleurales sin alteraciones. Corazón de tamaño normal. No se observa derrame pericárdico. Grandes vasos mediastínicos de trayecto y calibre normales. No se observan adenopatías mediastínicas, hiliares ni axilares. Catéter venoso central yugular derecho con extremo distal en vena cava superior. No se observa lesiones óseas agresivas.

Impresión:
Atelectasias subsegmentarias bibasales.